Hallazgos: Vía aérea principal permeable. Tubo traqueal con extremo a 23 mm. de la carina. Extenso enfisema paraseptal y centrolobulillar bilateral, mayor en los lóbulos superiores. Masa pulmonar sólida en la región central del lóbulo superior izquierdo, de bordes espiculados, con áreas de menor densidad en el centro, de límites mal definidos, que se extiende al tejido adiposo del mediastino y que impresiona comprometer las estructuras broncovasculares adyacentes, mide aproximadamente 43 x 32 mm. Opacidades de relleno alveolar en los lóbulos inferiores. Bronquiectasias y broncolectasias por tracción pulmonares bilaterales de predominio periférico y basal, asociadas a opacidades reticulares y panalización. Derrame pleural bilateral, a derecha con algunos contornos convexos. No se observa neumotórax. Defectos de llene parciales en vena yugular interna izquierda y vena innominada. Tronco de la arteria pulmonar de calibre normal. Corazón de tamaño conservado, con contenido hipodenso en la aurícula y orejuela a derechas sugerentes de trombos. Adelgazamiento e imagen lineal hipodensa subendocárdica apical del ventrículo izquierdo, compatibles con secuelas de infarto. Signos de cirugía de revascularización miocárdica. Extensas calcificaciones de arterias coronarias. Prótesis valvular mitral. Electrodos epicárdicos. Aorta de calibre normal, con extensas placas de ateroma parcialmente calcificadas y en troncos supraaórticos, de superficie irregular, especialmente en aorta descendente y con un trombo hacia el lumen de la aorta ascendente distal. Linfonodos mediastínicos prevasculares, paratraqueales superiores e inferiores bilaterales, subaórticos y supraclaviculares izquierdos aumentados de tamaño hasta 16 mm. Catéter yugular derecho con extremo en vena cava superior. Sonda enteral avanzada a abdomen. Esternotomía y alambres de cerclaje esternales continuos.
Impresión: Masa pulmonar central izquierda de aspecto neoplásico. Áreas de relleno alveolar en los lóbulos inferiores, que puede ser de origen inflamatorio o neoplásico. Signos de enfermedad pulmonar difusa con fibrosis asociada a enfisema pulmonar. Derrame pleural bilateral con signos de loculación a derecha. Trombosis parcial de venas yugular interna e innominada y trombo intracavitario auricular derecho. Severa ateromatosis cálcica aórtica, de troncos supraaórticos y arterias coronarias, con placas de aspecto vulnerable aórticas y trombo en aorta ascendente distal. Adenopatías mediastínicas bilaterales y supraclaviculares izquierdas.